TC de tórax

Hallazgos:
Examen técnicamente adecuado, con buena opacificación de la arteria pulmonar y sus ramas. No se observan defectos de llene en el árbol arterial pulmonar compatibles con trombos. Tronco de la arteria pulmonar de 29 mm de diámetro. Cámaras cardiacas de tamaño conservado, con relación VD/VI < 1. Grandes vasos mediastínicos sin alteraciones. Adenopatías mediastínicas, paratraqueal derecha, subaórtica e hiliares bilaterales, de hasta 25 mm de eje mayor. Superficies pleurales y pericardio sin alteraciones. No se observa derrame. Árbol traqueo-bronquial principal permeable. Extensas áreas parcheadas de vidrio esmerilado, de predominio a derecha, asociado a focos de condensación mal delimitados, de predominio peribroncobvascular y en ambas bases, de mayor magnitud a derecha. Nódulo subpleural de 6 mm eadyacente a la cisura menor, que puede corresponder a un Linfonodo. Esqueleto torácico sin lesiones traumáticas ni infiltrativas evidentes.

Impresión diagnóstica:
Examen sin evidencias de tromboembolismo pulmonar. Extensas áreas de vidrio esmerilado y focos de condensación bibasales, de predominio a derecha, asociado a adenopatías mediastínicas e hiliares, que pueden estar en contexto inflamatorio-infeccioso.